TC de tórax

Descripción de hallazgos:
Árbol tráqueo-bronquial principal permeable. Grandes vasos mediastínicos de trayecto y calibre normal. Calcificaciones parietales en la aorta descendente. No se observa linfonodos mediastínicos aumentados de tamaño. Engrosamiento septal interlobulillar, periférico, bilateral, de predominio basal asociado a engrosamiento del intersticio axial. Enfisema centrolobulillar leve, de predominio en lóbulos superiores. Focos de relleno alveolar a nivel de los segmentos posterior y superior del LID asociada a pequeñas densidades centrolobulillares mal delimitadas en los segmentos posterior del lóbulo superior derecho, lateral del lóbulo medio y en lóbulo inferior derecho. Tenue vidrio esmerilado pulmonar bilateral difuso, algo mayor en los lóbulos superiores, inespecífico. Tres nódulos pequeños menores a 2 mm, calcificados. (Imágenes 193, 214, 227). Derrame pleural moderado bilateral. Corazón aumentado de tamaño, a expensas del VI, que mide aproximadamente 63 mm de diámetro. Adelgazamiento del la pared apical del VI, con una fina imagen lineal hipodensa subendocárdica. Extensas calcificaciones coronarias. No se observa derrame pericárdico. Espondilosis dorsal. No se observa lesiones óseas destructivas. Contenido hiperdenso en el lumen vesicular.

Impresión:
Focos de condensación en lóbulo inferior derecho y nódulos centrolobulillares derechos, compatibles con proceso inflamatorio - infeccioso. Derrame pleural bilateral moderado. Signos de edema pulmonar. Enfisema pulmonar leve. Dilatación y secuelas isquémicas apicales del VI. Ateromatosis aortocoronaria. Posible colelitiasis.